TC de tórax
Hallazgos: Prácticamente todos los nódulos pulmonares han aumentado su tamaño en forma significativa (uno del segmento superior del lóbulo inferior derecho creció de 1.5 cm a 2.6 cm de diámetro, otro del segmento basal medial creció de 1.6 cm a 2.6 cm, uno del segmento basal lateral del lóbulo inferior izquierdo creció de 1.2 a 1.8 cm). Además aparecieron dos nuevos nódulos pulmonares, uno en el segmento posterior del lóbulo superior derecho de 3 mm de diámetro y otro en el segmento basal posterior del lóbulo inferior izquierdo de 9 mm de diámetro. Algunos linfonodos paracardíacos y supradiafragmáticos han aumentado su tamaño con respecto a control previo y linfonodos mediastínicos paraaórticos. Las estructuras vasculares mediastínicas no presentan alteraciones. Cámaras cardíacas de tamaño normal. No se observa derrame pleural ni derrame pericárdico.
Impresión diagnóstica: Aumento de tamaño de las metástasis pulmonares y aparición de dos nuevas lesiones. Aumento de tamaño de linfonodos mediastínicos .